INFORME DE TC DE TÓRAX

HALLAZGOS:
Árbol traqueo-bronquial principal permeable. Focos de condensación en los segmentos superior del LII y basal anterior del LID, este último nodular, con una cavitación central, los que miden aproximadamente 52 y 35 mm, respectivamente. Algunos nódulos pulmonares bilaterales de hasta 5 mm. Corazón de tamaño normal. Pericardio sin alteraciones. Grandes vasos mediastínicos de trayecto y calibre normal. Como variante anatómica se aprecia el origen común del tronco braquiocefálico y la arteria carótida común izquierda. No se observa derrame pleural. Linfonodos cervicales inferiores de hasta 9 mm. Linfonodos paratraqueal inferior izquierdo y subcarinales de hasta 14 mm. Elementos de osteosíntesis en columna dorsal, que producen artefacto por endurecimiento del haz, que degrada la calidad de la imagen.

IMPRESIÓN:
Focos de condensación bilaterales, uno de ellos cavitado, que pudieran estar en contexto de cuadro infeccioso multifocal o de vasculitis. Nódulos pulmonares bilaterales de naturaleza indeterminada. Adenopatías mediastínicas.